Informe de TC de tórax
Descripción de hallazgos: Artefacto por movimiento respiratorio. Vía aérea principal permeable. No se observa focos de condensación. Nódulo pulmonar sólido subpleural de 9 mm en el segmento basal anteromedial del lóbulo inferior izquierdo (imagen 166). Nódulo sólido en el segmento lateral del lóbulo medio de 6 mm (imagen 196). Otros pequeños nódulos pulmonares hasta 4 mm bilaterales. No se observa derrame pleural. Grandes vasos mediastínicos permeables y de calibre conservado. Corazón de tamaño normal. Linfonodos paracardíacos derechos de hasta 7 mm. Restantes grupos nodales mediastínicos menores de 10 mm. Linfonodos hiliares bilaterales de hasta 10 mm. Linfonodos axilares de morfología redondeada, también hasta 10 mm. Nódulo tiroideo hipodenso en el lóbulo izquierdo de 9 mm. Esqueleto torácico sin lesiones destructivas.
Impresión: Nódulos pulmonares bilaterales de naturaleza indeterminada. Pequeñas adenopatías paracardíacas derechas, axilares e hiliares bilaterales inespecíficas.